ANTECEDENTES CLÍNICOS: Disección aórtica. Endoprótesis en la aorta torácica. Control. Se compara con tomografía de junio de 2018.
HALLAZGOS: Aorta ascendente trayecto y calibre normal. Endoprótesis que cubre parte del cayado y de la aorta descendente proximal, sin signos de migración, permeable. Se observa trombosis por fuera de la prótesis en este segmento. En la región distal de la prótesis y hacia la aorta descendente persiste el flap de disección sin cambios. La endoprótesis cubre el origen de la arteria subclavia izquierda, que se observa trombosada en su origen. Derivación carótido subclavia permeable. Las medidas de la aorta no presentan variaciones, mide 43 mm en el cayado, 44 mm en la aorta descendente proximal y 44 mm en el tercio medio. No se observan signos de complicación. Corazón y arteria pulmonar sin variaciones. No se observan adenopatías mediastínicas o hiliares. Tráquea y bronquios permeables. Parénquima pulmonar sin focos de condensación ni nódulos sospechosos. Atelectasia adyacente a la aorta descendente. Superficies pleurales normales.
IMPRESIÓN DIAGNÓSTICA: Disección aórtica tipo B tratada con endoprótesis en el cayado y aorta descendente proximal, sin cambios al comparar con estudio anterior.